Informe de TC de tórax
Hallazgos: Se observa pequeña colección superficial anterior izquierda sin cambios. Articulación esternoclavicular y primera articulación estenocostal izquierda con distensión sinovial, sin cambios. La colección apical izquierda descrita en examenes anteriores ha disminuido notablemente su volumen, persisitiendo una pequeña burbuja área y partes blandas de 36 mm de diámetro mayor, con catéter tipo pigtail en su interior. Enfisema paraseptal moderado a severo de predominio en lóbulos superiores, sin cambios. No se observan masas ni condensaciones pulmonares. Placas cálcicas parietales aórticas y coronarias, sin cambios. Persisten atelectasias subsegmentarias descritas en ambos lóbulos inferiores. Árbol tráqueo-bronquial principal permeable. Grandes vasos mediastínicos de trayecto y calibre normal. No se observa linfonodos mediastínicos aumentados de tamaño. Corazón de tamaño normal.
Impresión diagnóstica: Disminución significativa de tamaño de la colección apical izquierda, con pig tail in situ. Enfisema pulmonar. Ateromatosis aortica y coronaria.